TOMOGRAFÍA COMPUTADA DE TÓRAX

HALLAZGOS:
Artefacto de movimiento que limita la evaluación del examen. Buena opacificación de la arteria pulmonar y sus ramas. No se observan defectos de llene en el árbol arterial pulmonar compatibles con trombos. Tronco de la arteria pulmonar de 27 mm de diámetro. Cámaras cardiacas de tamaño conservado, con relación VD/VI < 1. Resto de los grandes vasos mediastínicos sin alteraciones. Vía aérea principal permeable con tubo traqueal bien posicionado a 45 mm de la carina. Secreciones en bronquio fuente derecho. Se ha resuelto foco de condensación del lóbulo inferior derecho, persistiendo unos pequeños nódulos centrolobulillares de menor densidad en estudio previo. Bandas pleuroparenquimatosas en lóbulos superiores y língula de aspecto secuelar sin cambios. No se identifica derrame pleural ni neumotórax. No se observan linfonodos mediastínicos aumentados de tamaño. Pequeño trayecto fistuloso cervical anterior que comunica el istmo tiroideo con la piel, sin colecciones adyacentes, posiblemente en área de traquestomía. Fracturas antiguas de arcos costales anteriores. Catéter doble lumen subclavio izquierdo y catéter venoso central de inserción periférica con extremos distales en atrio derecho Sonda de alimentación cursando través del esófago con extremo distal en antro gástrico.

IMPRESIÓN DIAGNÓSTICA:
Examen sin signos de tromboembolismo pulmonar. Resolución del foco de condensación basal derecho y disminución en extensión y densidad de los nódulos centrolubilillares ipsilaterales. Pequeño trayecto fistuloso cervical anterior, sin colecciones. Resto sin variaciones.